Descripción de hallazgos: Árbol traqueo bronquial principal permeable. Extensa condensación con moderado aumento de volumen que compromete segmento posterior del lóbulo superior y la totalidad del lóbulo inferior derecho, el resto del parénquima pulmonar es de evaluación limitada por artefacto de movimiento respiratorio, hay múltiples pequeñas opacidades de distribución peribronquial bilaterales. Hay una atelectasia pasiva del todo el lóbulo inferior izquierdo en relación a derrame pleural izquierdo de moderada a severa cuantía, donde no se demuestra realce de las hojas pleurales. Mínimo derrame pleural derecho. La aorta torácica se ve moderadamente tortuosa, y presenta una leve dilatación a nivel del istmo que impresiona corresponder a variante anatómica. Arteria pulmonar de calibre normal. Como variante anatómica se observa una vena cava superior izquierda persistente que drena a nivel del seno coronario. El corazón aparece de tamaño normal, hay leve derrame pericárdico. Aumento mal delimitado de la densidad del tejido adiposo mediastínico, sin observar oclusión ni estenosis de las estructuras vasculares mediastínicas por lo que más probablemente corresponde a compromiso inflamatorio o infiltrativo. Adenopatía para traqueal inferior derecha de 14 mm de diámetro menor. A nivel de la pared torácica para esternal superior izquierda se ve aumento de volumen que compromete el plano muscular y celular subcutáneo asociado a engrosamiento del plano dermo epidérmico pudiera corresponder a compromiso secundario de su enfermedad sin poder descartar una reacción actínica, correlacionar con antecedentes. Vía venosa central por vía subclavia derecha con extremo distal a nivel de la vena cava superior. Sonda enteral por el esófago torácico con extremo distal dirigido hacia el abdomen.
Impresión diagnóstica: Extenso foco de condensación compatible con neumonía comprometiendo la mayor parte del lóbulo inferior derecho y el lóbulo superior derecho. El resto del parénquima pulmonar muestra un compromiso difuso más probablemente de origen infeccioso. Derrame pleural izquierdo de moderada cuantía que determina atelectasia del lóbulo inferior. Aumento de densidad y de volumen del mediastino y de la pared torácica para esternal superior izquierda, cuyo aspecto sugiere un origen infiltrativo o inflamatorio. Leve derrame pericárdico. Adenopatia mediastínica.